Tomografía computada de tórax
Descripción de hallazgos: Árbol tráqueo-bronquial principal permeable. Grandes vasos mediastínicos de trayecto y calibre normal. Pulmones bien insuflados, sin sombras de condensación. El nódulo de 4 mm del segmento anterior de lóbulo superior derecho ha desaparecido. El nódulo de 2 mm en l segmento anterior del lóbulo superior derecho ha permanecido estable. No se visualizan nuevos nódulos pulmonares, Enfisema paraseptal leve de ambos lóbulos superiores. No se observa derrame pleural. No se observa linfonodos mediastínicos aumentados de tamaño. Corazón de tamaño normal.
Impresión diagnóstica: Nódulo pulmonar estable. El otro nódulo ha desaparecido. Enfisema leve.